Descripción de hallazgos:
Árbol traqueo-bronquial principal permeable. Pulmones adecuadamente insuflados, sin imágenes de condensación ni nódulos mayores a 3 mm.. Superficies pleurales y pericardio sin alteraciones. Corazón de tamaño normal. Se observa reservorio de quimioterapia en la pared torácica anterior izquierda, con su extremo en el tercio distal del tronco venoso braquiocefalico izquierdo. La vena subclavia desde el ingreso del catéter y el tronco braquiiocefálico no presentan flujo demostrable con medio de contraste , lo que se asocia a circulación colateral prevascular y paravertebral. También se aprecia trombosis de la vena yugular interna izquierda Pequeños ateromas calcificados de la aorta descendente. Se observa aumento del número de linfonodos paratraqueales, el mayor mide hasta 9 mm de diámetro, inespecificos. Esqueleto torácico sin lesiones.

Impresión:
Trombosis venosa crónica de vena subclavia distal, yugular interna y del tronco venoso braquiocefalico izquierdo. Linfonodos paratraqueales levemente aumentados de tamaño.